Antecedentes clínicos de Tu gástrico en etapificación. Hallazgos. Tráquea y bronquios de calibre normal, permeables. No se identifican lesiones nodulares pulmonares ni áreas de condensación. Superficies pleurales sin engrosamientos o derrame. Corazón de tamaño normal. Arteria pulmonar de calibre conservado. Aorta de calibre y trayecto normales. Vena cava superior y troncos vasculares supraaórticos de calibres conservados. Emergencia de arteria vertebral izquierda desde el cayado aórtico como variante de la normalidad. No se identifican adenopatías paraesofágicas ni en distintos grupos linfáticos del mediastino. Dilatación esofágica con nivel líquido en su interior. Importante engrosamiento parietal concéntrico que compromete el esófago distal a 5. 5 cm del cardias, unión esofagogástrica y la región subcardial a 4. 4 cm del cardias. El engrosamiento parietal presenta calcificaciones en su espesor y mide espesor máximo de 23 mm a nivel de unión esofagogástrica. No se identifican lesiones óseas destructivas. Cambios degenerativos y múltiples nódulos de Schmorl en plataformas vertebrales. Hemangioma en cuerpo vertebral dorsal. Acentuación de la cifosis dorsal, con leve disminución de altura de algunos cuerpos vertebrales.
Impresión: Tu gastroesofágico en etapificación. Proceso expansivo que compromete esófago distal, unión esofagogástrica y región subcardial gástrica que corresponde a Tu de acuerdo a antecedentes clínicos. Determina dilatación esofágica proximal de carácter obstructivo. No hay evidencias compromiso metastásico en tórax.